TC de tórax

Descripción de hallazgos:
Árbol tráqueo-bronquial principal permeable. Grandes vasos mediastínicos de trayecto y calibre normal. Calcificaciones parietales aórticas y coronarias. Calcificaciones en la válvula aórtica. Opacidades difusas reticulares y en vidrio esmerilado asociado a bronquiectasias y bronquioloectasias de predominio basal y periférico. Se observan áreas de panalización principalmente en segmentos basales de lóbulos inferiores. No se observa derrame pleural. No se observa linfonodos mediastínicos aumentados de tamaño. Linfonodo calcificado mediastínico e hiliar derecho. Corazón de tamaño normal. Incidentalmente se observa un cálculo vesicular de 13 mm. Pequeño cálculo renal derecho de 3 mm. parcialmente visualizado en los cortes disponibles

Impresión:
Enfermedad pulmonar difusa fibrosa con patrón tipo UIP.